Descripción de hallazgos: Pulmones adecuadamente insuflados. No se observa imagen de condensación ni nódulos sospechosos. Corazón de tamaño normal. Leve derrame pericárdico. Ateromatosis coronaria. Escasa representación de las venas yugular interna innominada izquierdas, con desarrollo de circulación colateral de la pared torácica y mediastínica. Restantes vasos del mediastino permeables y de calibre conservado. Calcificaciones en troncos supraaórticos y placas de ateroma hipodensas aórticas. Esqueleto torácico sin lesiones traumáticas ni infiltrativas evidentes. Reservorio de quimioterapia en pared torácica superior izquierda con extremo distal insinuado en vena cava superior.
Impresión diagnóstica: Sin hallazgos de diseminación torácica de su enfermedad de base. Leve derrame pericárdico. Signos de trombosis venosa crónica yugular e innominada izquierda. Ateromatosis aortocoronaria.